Descripción de hallazgos:
Artefacto de movimiento respiratorio. Árbol tráqueo-bronquial principal permeable, con tubo endotraqueal cuyo extremo distal se insinúa en bronquio fuente izquierdo. Grandes vasos mediastínicos de trayecto y calibre normal. Ateromatosis cálcica del cayado aortico. Dudoso defecto de llene en el origen de la arteria del lóbulo medio que impresiona extenderse hacia la arteria del segmento medial del lóbulo medio. Arteria pulmonar principal de calibre normal. Relación ventrículo izquierdo/ventrículo derecho mayor a 1. Pulmones hipo insuflados, con áreas de vidrio esmerilado difuso en este contexto. Imágenes de condensación- atelectasias de ambos segmento basales de lóbulos inferiores por ascenso diafragmático. Leve derrame pleural bibasal. No se observa linfonodos mediastínicos aumentados de tamaño. Corazón de tamaño normal. Esófago con sonda enteral avanzada hacia estómago. Nódulo tiroideo de 24 mm a derecha.

Impresión:
Defecto parcial en el origen de la arteria del lóbulo medio, puede ser artefactual por movimiento o corresponder a trombo. Se podría caracterizar con angioTAC de tórax. Pulmones hipoinsuflados con atelectasias de segmentos basales bilaterales. Leve derrame bibasal. Nódulo tiroideo derecho.